Informe de TC de tórax
Hallazgos: Sospecha de tromboembolismo pulmonar. Hallazgos. Contraste adecuado de la arteria pulmonar y sus ramas, no se identificaron defectos de llenado que sugieran trombos. Tronco de la arteria pulmonar de calibre normal. Corazón de tamaño normal. No se observa derrame pericárdico. Aorta torácica de calibre normal, con algunas placas de ateroma parietales, así como en los troncos supraaórticos. No se observan adenopatías ni derrame pleural. Vía aérea principal permeable. Secreciones traqueales. No se observa focos de condensación ni nódulos sospechosos. Opacidades en vidrio esmerilado bibasales, de aspecto hipoventilatorio. No se identifica lesiones óseas de carácter agresivo.
Impresión diagnóstica: Sin evidencias de tromboembolismo pulmonar. Ateromatosis aórtica.